Informe de TC de tórax

Descripción de hallazgos:
Arbol traqueobronquial principal permeable. Estructuras vasculares mediastínicas sin alteraciones. Cámaras cardiacas de tamaño normal. No se observa derrame pericárdico. No se observa linfonodos mediastínicos aumentados de tamaño. Pequeño nódulo hipodenso menor de 1 cm de diámetro en el lóbulo tiroideo izquierdo. Bandas atelectásicas en el lóbulo inferior derecho, donde se observa también un pequeño foco de condensación periférico en los segmentos basales posterior y lateral. Nódulos calcificados de aspecto residual en este lóbulo. Ganglio calcificado paraesofágico inferior derecho.